Informe de TC de tórax

Hallazgos:
Defecto de llene en la arteria para el segmento inferior de la língula compatible con trombo pulmonar. Cámaras cardiacas de tamaño conservado, no se observa crecimiento de cámaras derechas. Grandes vasos mediastínicos permeales, diámetro conservado en a arteria pulmonar. Algunas placas de ateromatosis calcificada aórtica. Linfonodos mediastínicos aumentados de tamaño, el mayor paratraqueal inferior derecho, mide 16 mm. Superficies pleurales y pericardio sin alteraciones. Árbol traquebronquial principal permeable. Extensas opacidades en esmerilado con patrón de mosaico bilateral. En algunas zonas su caracterización está limitada por movimiento respiratorio. Esqueleto torácico sin lesiones evidentes.

Impresión:
Hallazgos compatibles con tromboembolismo pulmonar izquierdo de aspecto reciente en este estudio con protocolo no dirigido. Extensas opacidades en esmerilado con mosaico bilateral, inespecíficas. Considerar compromiso inflamatorio extenso, posiblemente asociado a infección. En el diagnóstico diferencial se deben considerar otras causas de ocupación alveolar, como edema y contenido hemático. Correlacionar con clínica y exámenes de laboratorio. Controlar. Adenopatías mediastínicas.